Descripción de hallazgos: Árbol traqueo-bronquial principal permeable, con secreciones en tráquea y bronquios fuentes. No se observan focos de condensación. Nódulos pulmonares bilaterales parcialmente calcificados, el mayor de ellos de 14 mm ubicado en el segmento apical del lóbulo superior derecho. Pequeños nódulos periféricos de 3 mm en el lóbulo superior izquierdo. Enfisema paraseptal y centroacinar de predominio en lóbulos superiores, sin cambios. Tenues opacidades reticulares y en vidrio esmerilado subpleurales en los lóbulos inferiores, asociadas a algunas imágenes quísticas, más acentuadas que en examen previo. Superficies pleurales y pericardio sin alteraciones. Corazón de tamaño normal. Calcificaciones coronarias y cambios postquirúrgicos de revascularización miocárdica. Grandes vasos mediastínicos de calibre y trayecto normales. Ateromatosis de la aorta y troncos supraaórticos. No se observan linfonodos mediastínicos mayores a 10 mm. Asas metálicas en esternón continuas. Esqueleto torácico sin lesiones destructivas.
Impresión: Enfisema pulmonar asociado a compromiso intersticial de lóbulos interiores que puede estar en contexto de enfermedad pulmonar asociada a tabaco. Nódulos pulmonares bilaterales parcialmente calcificados, sin cambios, de aspecto no agresivo. Ateromatosis aórtica y coronaria, con signos de revascularización miocárdica.